TC de tórax

Hallazgos:
Árbol traqueo-bronquial principal permeable. No se observan imágenes de condensación pulmonar. Se ha hecho evidente pequeño nódulo en vidrio esmerilado de 5 mm (51) en el segmento apical del lóbulo superior derecho, sin cambios respecto a estudio previo. No se identifican nódulos sospechosos. Superficies pleurales y pericardio sin alteraciones. Corazón de tamaño normal. Grandes vasos mediastínicos de calibre y trayecto conservado. Persiste adenopatía subaórtica de 11 mm en el eje corto. Esqueleto torácico sin lesiones traumáticas ni infiltrativas evidentes. Hemangioma cuerpo vertebral de T8. Tiroides aumentada de tamaño con nódulos bilaterales.

Impresión:
Nódulo en vidrio esmerilado en lóbulo superior derecho, sin cambios respecto a estudio previo. Adenopatía subaórtica sin variaciones. Nódulos tiroideos.